TC de tórax
Descripción de hallazgos: Árbol tráqueo-bronquial principal permeable. Grandes vasos mediastínicos de trayecto y calibre normal. La aorta ascendente mide 27 mm, y la descendente mide 21 mm. El tronco de la arteria pulmonar mide 23 mm. Pulmones bien insuflados, sin imágenes de condensación. Escasas imágenes de enfisema centrolobular bilateral y pequeños quistes pulmonares con contenido aéreo, sin variaciones. Numerosos nodulos pulmonares solidos bilaterales, sin cambios de tamaño, salvo uno del lobulo inferior derecho que ha disminuido. No se observa derrame pleural. No se observa linfonodos mediastínicos ni hiliares aumentados de tamaño. Corazón de tamaño normal.
Impresión diagnóstica: Nódulos pulmonares sólidos estables en tamaño y uno en remisión.